Descripción de hallazgos:
Árbol tráqueo-bronquial principal permeable. Múltiples masas y nódulos pulmonares sólidos, bilaterales, redondeados, de contornos bien definidos, distribuidos al azar, que miden entre 5 y 78 mm. Respecto al examen anterior algunos están de mayor tamaño y han aparecido otros nódulos de las mismas características. No observo imágenes de condensación. Grandes vasos mediastínicos de trayecto y calibre normal. No se observa derrame pleural. No se observa linfonodos mediastínicos aumentados de tamaño. Corazón de tamaño normal.

Impresión diagnóstica:
Masas y nódulos pulmonares bilaterales compatibles con implantes secundarios que han aumentado de tamaño y han aparecido en nuevas localizaciones.